Tomografía computada de tórax

Descripción de hallazgos:
Vía aérea central permeable. Secreciones ocupando parcialmente la luz del bronquio derecho. Algunas dilataciones cilíndricas de bronquios segmentarios distales en ambas bases. Opacidades mal delimitadas, periféricas de relleno alveolar en segmentos basales del lóbulo inferior derecho. Imagen sugerente de bulla subpleural en el lóbulo inferior derecho. No observo neumotórax. Corazón y grandes vasos mediastino de calibre y trayecto normal, calcificación ateromatosa de la aorta y las coronarias. No observo derrame pleural ni pericárdico.

Impresión diagnóstica:
Opacidad en el lóbulo inferior derecho , sugerente de foco neumónico. Secreciones intrabronquiales en el bronquio derecho. Ateromatosis aortocoronaria. Leves dilataciones bronquiectásicas basales.